Tomografía computada de tórax

Descripción de hallazgos:
Adquisición en prono, con artefacto de movimiento que limita parcialmente el estudio. Examen técnicamente suficiente, con buena opacificación de la arteria pulmonar y sus ramas. No se identifican defectos de llene sugerentes de trombos. Tronco de la arteria pulmonar es de calibre normal. Cámaras cardiacas de tamaño conservado, con relación VD/VI < 1. Grandes vasos mediastínicos de trayecto y calibre conservados. Catéter venoso subclavio derecho y de inserción periférica izquierdo ambos con extremos distales en vena cava superior. Catéter venoso central yugular derecho con extremo distal en unión cavo atrial. No se observa linfonodos mediastínicos mayores a 10 mm. Superficies pleurales y pericardio sin alteraciones. Sonda enteral con extremo distal en el fondo gástrico. Árbol traqueo-bronquial principal permeable, con escasas secreciones traqueales. Tubo traqueal con extremo distal a 14 mm de la carina, en posición baja. Significativa menor densidad y extensión de los focos neumónicos bilaterales, con regresión del componente en vidrio esmerilado y de las condensaciones en lóbulos inferiores, persistiendo focos de condensación en el aspecto anterior de los lóbulos inferiores, língula y LM. Esqueleto torácico sin lesiones de aspecto agresivo. Leve acuñamiento anterior del cuerpo vertebral de C6, sin cambios. Cambios edematosos de la pared torácica anterior.

Impresión:
Sin evidencia de tromboembolismo pulmonar. Significativa regresión de la extensión y densidad del compromiso parenquimatoso pulmonar, con persistencia de focos de condensación en los segmentos más declives en esta adquisición en prono. Tubo traqueal en posición algo baja. Resto sin cambios.